Tomografía computada de tórax

Hallazgos:
Árbol tráqueo-bronquial principal permeable. Grandes vasos mediastínicos de trayecto y calibre normal. Pulmones bien insuflados. En el segmento apico posterior del LSI, los tres nodulos solidos agrupados no presentan cambios (el mayor de aproximadamente 7 mm). , No se observa derrame pleural. No se observa linfonodos mediastínicos aumentados de tamaño. Corazón de tamaño normal.

Impresión:
Nódulos sólidos del LSI benignos (más de dos años estables en tamaño).